Informe de TC de tórax

Hallazgos:
Árbol tráqueo-bronquial principal permeable. Pulmones adecuadamente insuflados. No se observa focos de condensación ni nódulos. No se observa derrame pleural. Grandes vasos mediastínicos de configuración y calibre normal. No se observa linfonodos mediastínicos aumentados de tamaño. Corazón de tamaño normal. Esternoplastía, con incremento del diámetro anteroposterior del tórax. En tomografía previa el diámetro menor era de 7,5 cm y ha aumentado a 9,6 cm.

Impresión diagnóstica:
Control de pectus excavatum operado.